Hallazgos: Examen técnicamente adecuado, con buena opacificación de la arteria pulmonar y de sus ramas. No se observan defectos de llene en el árbol arterial pulmonar compatibles con trombos. Tronco de la arteria pulmonar de 27 mm de diámetro. Cámaras cardiacas de tamaño conservado, con relación VD/VI < 1. Grandes vasos mediastínicos sin alteraciones. Se ha agregado una adenopatía paratraqueal suoperior derecha de 11mm. El resto de los linfonodos mediastínicos menores de 10mm. Superficies pleurales y pericardio sin alteraciones. Árbol traqueo-bronquial principal permeable. Múltiples nódulos pulmonares de distribución azarosa y de mayor tamaño que en el estudio previo, a modo de ejemplo el nódulo del segmento basal medial del LID (imagen 236) actualmente mide 9 mm (previo 5 mm) y el nódulo subpleural del segmento apicoposterior del LSI (imagen 138) mide 13 mm (previo 7 mm) No se observa foco de condensación, neumotórax ni derrame pleural. Esqueleto torácico sin lesiones agresivas evidentes. Hemangioma en T12. Reservorio de quimioterapia en región pectoral derecha con extremo distal del catéter en la vena cava superior.
Impresión: Examen sin evidencias de tromboembolismo pulmonar. Aumento de tamaño de los nódulos pulmonares de aspecto secundario. Adenopatía paratraqueal derecha.